Informe de TC de tórax
Hallazgos: Tráquea y bronquios permeables y de calibre conservado. En la mitad superior de ambos pulmones se observan focos de aumento de densidad en vidrio esmerilado, de distribución parchada, algunos de localización peribroncovascular y otros periféricos asociados a leve condensación subpleural. En las regiones inferiores no se visualizan alteraciones. No se observan nódulos pulmonares. Superficies pleurales normales. Grandes vasos de configuración y calibre conservado. Corazón de tamaño normal. Pericardio sin alteraciones. Linfonodos mediastínicos de tamaño normal. Pequeño traqueocele derecho.
Impresión diagnóstica: Las alteraciones visualizadas en los lóbulos superiores son inespecíficas. Pueden corresponder a un compromiso infeccioso.